TC de tórax

Hallazgos:
Vía aérea principal permeable. Leve dilatación y engrosamiento bronquial difuso en ambas bases pulmonares, con algunas imágenes de impactación mucosa. Condensación del segmento lateral del lóbulo medio asociada a engrosamiento septal inter e intra lobulillar y opacidades en vidrio esmerilado circundantes. Opacidades en vidrio esmerilado centrolobulillares de distribución parcheada basales derechas. Atelectasias subsegmentarias bibasales. No se observa derrame pleural. Corazón aumentado de tamaño, con calcificaciones valvulares. Aorta ascendente impresiona calibre conservado, con dilatación de la aorta descendente, la cual presenta trayecto tortuoso. Ateromatosis cálcica aortica. Múltiples adenopatías paratraqueales inferiores y subcarinales de hasta 13 mm. Ccambios degenerativos intervertebrales dorsales multisegmentarios.

Impresión:
Condensación del segmento lateral del lóbulo medio y opacidades en vidrio esmerilado, asociadas a dilatación y engrosamiento bronquial difuso de ambas bases pulmonares, con algunas imágenes de impactación mucosa, y adenopatías mediastínicas de aspecto reactivo. Estos hallazgos impresionan estar en contexto inflamatorio-infeccioso. Atelectasias subsegmentarias bibasales. Corazón aumentado de tamaño. Dilatación aneurismática de la aorta descendente. Ateromatosis calcificada aórtica.